Tomografía computada de tórax

Hallazgos:
Árbol tráqueo-bronquial principal permeable. Aorta dilatada a nivel de aorta ascendente, midiendo 4 cm en su diámetro transverso. Ateromatosis cálcica de la aorta torácica. Pulmones bien insuflados. Áreas de enfisema paraseptal y centrolobulillar en ambos lóbulos superiores. Se observan áreas de reticulo intralobulillar asociado a bronquiectasias y bronquiolectasias por tracción, y áreas de panalización, de distribución periférica y bilateral, sin gradiente cefalo-caudal,y con respeto relativo de los senos costofrenicos posteriores. Nódulo pulmonar de 1,2 cm de diámetro, de bordes regulares, sin calcificaciones en su interior, en el segmento lingular inferior del lóbulo superior izquierdo. No se observa derrame pleural. Linfondos subcarinales aumentados de tamaño, alcanzando hasta 16 mm en su eje menor. Linfonodos mediastinicos paratraqueales menores de 10 mm en el eje menor. Corazón de tamaño normal. Calcificaciones en arterias coronarias. Espondilosis dorsal

Impresión:
Enfermedad pulmonar difusa con combinación de enfisema y fibrosis. Nódulo pulmonar lingular de características indeterminadas. Dilatación de aorta ascendente. Ateromatosis cálcica aórtica y coronaria.